TC de tórax

Hallazgos:
Árbol traqueo-bronquial principal permeable. No se observa focos de condensación. Nódulos calcificados en ambos campos pulmonares, benignos. No se observa nódulos sospechosos. Moderado enfisema paraseptal y centrolobulillar, de predominio hacia los lóbulos y superiores, mayor a derecha, con algunas bulas apicales. No se identifica derrame pleural ni neumotórax. Superficies pleurales y pericardio sin alteraciones. Corazón de tamaño normal. Grandes vasos mediastínicos de calibre y trayecto normales. Placa ateromatosa calcificada en el ostium de la arteria subclavia izquierda y en arterias coronarias. Arterias bronquiales prominentes. No se observan linfonodos mediastínicos mayores de 10 mm. Adenopatía hiliar derecha de 12 mm y otros pequeños linfonodos hiliares izquierdos de 6 mm. Esqueleto torácico sin lesiones traumáticas ni infiltrativas evidentes. Puente óseo entre primer y segundo arcos costales posteriores derechos, como variante anatómica. Pequeño quiste renal izquierdo exofítico de 10 mm. Dos venas renales izquierdas, una con curso retroaórtico, como variante anatómica.

Impresión diagnóstica:
Adenopatía hiliar derecha, inespecífica. Moderado enfisema pulmonar. Ateromatosis aorto-coronaria.